TC de tórax
Hallazgos: Árbol traqueo bronquial principalmente permeable. Pulmones adecuadamente insuflados. Nódulo sólido periférico, lobulada y espiculado de 19 x 21 mm. con broncograma aéreo y bandas parenquimatosas que lo unen a la superficie pleural. No presenta calcificaciones en su espesor. Nódulo de 6 mm en el LII (imagen 78). Nódulos de 3 mm en el LID (imagen 94 y 102) Tenues opacidades nodulares en lóbulos superiores que sugiere una bronquiolitis respiratoria. Superficies pleurales y pericardio sin alteraciones. Corazón de tamaño normal. Grandes vasos mediastínicos de trayecto y calibre normales. En tronco de la arteria pulmonar mide 24 mm. La aorta ascendente mide 29 mm. No se observan linfonodos mediastínicos de más de 10 mm de diámetro menor. Esqueleto torácico sin alteraciones destructivas.
Impresión diagnóstica: Nódulo pulmonar en el LSI sospechoso de una lesión neoplásica. Se sugiere considerar evaluación histológica. Pequeños nódulos de naturaleza indeterminada.